Hallazgos:
Examen técnicamente adecuado, con buena opacificación de la arteria pulmonar y sus ramas. No se observan defectos de llene en el árbol arterial pulmonar compatibles con trombos. Tronco de la arteria pulmonar de 31 mm de diámetro. Resto grandes vasos mediastínicos sin alteraciones. Cámaras cardíacas aumentadas de tamaño en forma global, con relación VD/VI < 1. Ateromatosis aórtica y de arterias coronarias. No se observan linfonodos mediastínicos aumentados de tamaño. Derrame pericárdico leve. Derrame pleural moderado a derecha y leve a izquierda asociado a atelectasias pasivas basales bilaterales. Árbol traqueo-bronquial principal permeable. Engrosamiento bronquial. Pulmones adecuadamente insuflados, sin imágenes de condensación ni nódulos. Enfisema centrolobulillar y paraseptal. En imágenes de abdomen superior hígado aumentado de tamaño, leve dilatación de la vena porta, mide 14 mm, Esqueleto torácico sin lesiones traumáticas ni infiltrativas evidentes.

Impresión diagnóstica:
Examen sin evidencias de tromboembolismo pulmonar. Cardiomegalia asociada a derrame pleural y pericárdico y signos de congestión venosa pasiva hepática que pueden estar en contexto de insuficiencia cardíaca. Engrosamiento del intersticio axial que puede reflejar algún grado de edema intersticial. Derrame pleural moderado a derecha y leve a izquierda asociado a atelectasias pasivas basales bilaterales. Dilatación del tronco de la arteria pulmonar. Enfisema centrolobulillar y paraseptal. Ateromatosis aórtica y de arterias coronarias.